ANTECEDENTES CLÍNICOS:
Nódulo pulmonar solitario en estudio. No se cuenta con exámenes previos.

HALLAZGOS:
Vía aérea principal permeable. No se observa focos de condensación ni nódulos pulmonares sospechosos. Nódulos pulmonares bilaterales calcificados, benignos, el mayor en el segmento posterior del lóbulo superior derecho de 10 mm. No se observa derrame pleural. Superficie pleural lisa. Grandes vasos mediastínicos de calibre normal, con calcificaciones parietales en la aorta. Corazón de tamaño normal. Calcificaciones en arterias coronarias. No se observa derrame pericárdico. Linfonodos mediastínicos de tamaño normal, algunos calcificados, así como en el hilio derecho. Acentuados cambios degenerativos en columna vertebral, con acuñamiento del cuerpo vertebral de T12. Secuelas de fracturas costales posteriores izquierdas. Nódulos hipodensos exofíticos en el riñón derecho de aspecto quístico de hasta 14 mm.

IMPRESIÓN:
Ateromatosis aortocoronaria. Acuñamiento vertebral de T12, de aspecto degenerativo.